Tomografía computada de tórax

Hallazgos:
Artefacto de movimiento. Adecuado contraste de arteria pulmonar y ramas principales. No se observa defectos de llene sugerente de trombos. El tronco de la arteria pulmonar mide 25 mm. Corazón de tamaño normal, con una relacion ventrículo derecho - ventrículo izquierdo menor a 1. Aorta torácica permeable y de calibre normal. Linfonodos mediastínicos de tamaño normal. Linfonodo hiliar derecho de 7 mm. Vía aérea principal permeable. Pequeña opacidad focal en vidrio esmerilado en la periferia del segmento basal lateral del lóbulo inferior izquierdo, inespecífica. Nódulo pulmonar subpleural de 2 mm en el lobulo medio. No se observa derrame pleural ni neumotórax.

Impresión:
Examen sin evidencias de tromboembolismo pulmonar.